Tomografía computada de tórax
Hallazgos: Vía aérea traqueobronquial permeable. Bronquiectasia cilíndrica aislada en la periferia del segmento lingular inferior. No se identifican condensaciones. Nódulo calcificado de 6 mm en la periferia del segmento posterior del lóbulo superior derecho. Fibrosis periostiofítica en el lóbulo inferior derecho. Superficies pleurales lisas. Corazón de tamaño normal. Pericardio sin alteraciones. No se identifican linfonodos mediastínicos aumentados de tamaño. Placas de ateroma calcificadas en aorta torácica, abdominal y arterias coronarias. Lesión nodular en la región cervical prevertebral izquierda, de 24 mm, adyacente al lóbulo tiroideo izquierdo. En cuerpo de D4 se identifica una lesión nodular esclerótica de 10 mm. En cuerpo vertebral L1 se identifica un área hipodensa a derecha, con aumento de la trabeculación, con aspecto de un hemangioma. Dilatación de la vía biliar extrahepática, el colédoco mide 10 mm. Cicatrices parenquimatosas renales bilaterales. Diverticulosis de colon.
Impresión: Bronquiectasia aislada en la língula. Ateroesclerosis de aorta torácica y coronaria. Imagen nodular en la región cervical prevertebral izquierda, que impresiona dependiente de la glándula tiroides. Se sugiere complementar con ecografía cervical si clínicamente se justifica.